HALLAZGOS: Vía aérea principal permeable. No se observa focos de condensación ni nódulos pulmonares sospechosos. Pequeño nódulo calcificado apical derecho, benigno. Leve enfisema pulmonar centrolobulillar. Bandas atelectásicas bibasales. Pequeños nódulos hipodensos tiroideos bilaterales. Grandes vasos mediastínicos permeables y de calibre normal. Placas de ateroma parcialmente calcificadas parietales aórticas, con placa hipodensa de superficie ulcerada en la aorta descendente supradiafragmática. Corazón de tamaño normal, no se observa derrame pericárdico. Linfonodos mediastínicos e hiliares de tamaño normal. No se observa derrame pleural. Sin lesiones óseas de carácter destructivo.
IMPRESIÓN DIAGNÓSTICA: Sin evidencia de diseminación torácica. Ateromatosis aórtica, con placas de aspecto vulnerable en la aorta ascendente. Enfisema pulmonar.